Informe de TC de tórax
Descripción de hallazgos: Árbol tráqueo-bronquial principal permeable. Tráquea cervical distal de paredes difusamente engrosadas, levemente estenótica a nivel subglótico, donde el lumen mide 9 x 28 mm en inspiración, y disminuye levemente a 6,5 por 26 mm en la espiración. Pequeño quiste paratraqueal derecho en tráquea cervical. Grandes vasos mediastínicos de trayecto y calibre normal. Moderada calcificación del arco aórtico y arterias coronarias. Nódulo en vidrio esmerilado de 5 mm en LSD (imagen 38 ) Nódulo de 4 mm en LSI (imagen 57) . Los nódulos descritos no presentan variaciones, no se observan otros nódulos mayores de 4 mm. Atelectasia pasiva parcial de segmentos basales del lóbulo inferior derecho. No se identifica derrame pleural , adherencia a nivel de seno costofrénico derecho. No se observan adenopatías mediastínicas Corazón de tamaño normal. No se identifican lesiones óseas torácicas destructivas.
Impresión: Leve estenosis de la tráquea subglótica. Nódulos pulmonares, estables respecto a estudio precedente. Ateromatosis aortica y subclavia izquierda.